Tomografía computada de tórax
Descripción de hallazgos: Se cuenta con examen previo realizado el día 28 de septiembre del 2012 respecto del cual persiste visualización de focos de relleno alveolar, predominantemente a nivel bibasal, de significativa menor cuantía respecto a examen previo disponible. No han aparecido nuevos focos de condensación. Leve derrame pleural a izquierda, con atelectasia pasiva de los segmentos dependientes, de similar cuantía respecto a examen previo. No se identifica defectos de lleno sugerentes de tromboembolismo pulmonar. El resto del examen sin cambios significativos respecto a examen previo.
Impresión: Control de neumonía multifocal con significativa disminución de áreas de consolidación principalmente a nivel del lóbulo inferior derecho. Leve derrame pleural izquierdo, de similar cuantía respecto a examen previo.